Tomografía computada de tórax

Descripción de hallazgos:
Aorta torácica de trayecto conservado en todos sus segmentos. Medidas de la aorta: Segmento Medida (mm) Anillo valvular aórtico 24 x 19 Porción sinusal 30 Unión sino-tubular 26 Aorta ascendente proximal 29 Aorta ascendente distal 30 Arco aórtico pre tronco arterial braquicefalico 29 Diámetro lumen stent 16 Aorta post stent Aorta a la altura del tronco celíaco 35 18 Aorta a la altura de la arteria mesentérica superior 17 Aorta a la altura de las arterias renales 15 Aorta infrarrenal 14 El arco aórtico presenta origen conjunto del tronco innominado y carótida común izquierda, ambas permeables. Arteria subclavia izquierda también se encuentra permeable. Inmediatamente posterior al nacimiento de la arteria subclavia izquierda se identifica una endoprótesis metálica, con lumen de adecuado calibre y permeable, sin evidencia de roturas. Tronco de la arteria pulmonar de 23 mm de diámetro. Corazón de tamaño normal. No se observa engrosamiento ni derrame pericárdico. No se visualizan adenopatías hiliares ni mediastínicas. Árbol traqueobronquial principal permeable. No se observan focos de condensación ni nódulos mayores de 5 mm. Esqueleto torácico sin evidencia de lesión ósea traumática ni destructiva.

Impresión diagnóstica:
Control de coartación aórtica tratada con endoprótesis, sin signos de complicación. Leve dilatación de la aorta descendente distal a la endoprótesis, sin cambios.